TC de tórax

Hallazgos:
Vía aérea principal permeable. No se observa focos de condensación ni nódulos pulmonares sospechosos. No se observa derrame pleural. Superficie pleural lisa. Grandes vasos mediastínicos permeables y de calibre normal. Escasas placas de ateroma parietales aórticas. Corazón de tamaño normal. No se observa derrame pericárdico. No se identifica adenopatías mediastínicas, hiliares ni axilares. Esqueleto torácico sin lesiones destructivas.

Impresión:
Sin hallazgos significativos.